Informe de TC de tórax
Descripción de hallazgos: Árbol tráqueo-bronquial principal permeable con algunas secreciones mucosas en la tráquea y a nivel del bronquio fuente derecho. Foco de condensación periférica de base pleural en el segmento ápico-posterior de lóbulo superior izquierdo y en el segmento basal posterior del lóbulo inferior izquierdo compatible con infartos de similar tamaño que en estudio previo. Atelectasias subsegmentarias bibasales y en língula, de similares características que en estudio previo. Derrame pleural izquierdo de leve cuantía, sin cambios. Corazón de tamaño normal, pericardio sin alteraciones. Linfonodos prevasculares de hasta 10 mm. Vasos supraaórticos de calibre conservado, permeables. El tronco de la arteria pulmonar ha disminuido de calibre, en estudio previo medía 45 mm, actualmente mide 40 mm. Defecto intraluminal en la rama pulmonar izquierda, de menor tamaño, se extiende aún en ramas segmentarias basales izquierdas. No se han agregado nuevos defectos intraluminales. Ya no se observa catéter venoso central. Sonda enteral avanzada hasta segunda porción del duodeno. No se observan lesiones óseas traumáticas ni destructivas. Cambios degenerativos de la columna cérvico-dorsal.
Impresión: Infartos pulmonares de lóbulo superior e inferior izquierdo, de similar tamaño que en estudio previo. Tromboembolismo persistente en rama pulmonar izquierda, sin nuevos defectos, de menor magnitud que en estudio previo. Dilatación del tronco de la arteria pulmonar, aunque de menor magnitud que en estudio previo. Derrame pleural izquierdo laminar, de similar cuantía que estudio previo. Ateromatosis aórtica.